Descripción de hallazgos: Tráquea y bronquios principales permeables y de calibre normal. No se observan nódulos, focos de condensación ni signos de enfermedad intersticial. Superficies pleurales normales. Grandes vasos de configuración y calibre conservado. Corazón de tamaño normal. No se observa linfonodos hiliares o mediastínicos aumentados de tamaño. Incidentalmente se observa la glándula tiroides aumentada difusamente de tamaño.
Impresión diagnóstica: Tomografía Axial Computada de Tórax sin hallazgos patológicos. Bocio como hallazgo incidental.